TC de tórax
Hallazgos: Árbol tráqueo-bronquial principal permeable. Lobectomía media. Grandes vasos mediastínicos de trayecto y calibre normal. Numerosos nódulos pulmonares bilaterales sin cambios. En el lóbulo superior izquierdo ha aparecido un pequeño nódulo periférico de 2 mm. No se observa derrame pleural. No se observa linfonodos mediastínicos aumentados de tamaño. Corazón de tamaño normal.
Impresión: Nódulos pulmonares preexistentes sin cambios. Aparición de micromódulo periférico en el segmento anterior del lóbulo superior izquierdo.